Informe de TC de tórax
Descripción de hallazgos: Vía aérea principal permeable. No se observa focos de condensación ni nódulos pulmonares mayores de 4 mm. No se observa derrame pleural. Grandes vasos mediastínicos permeables y de calibre normal. Corazón de tamaño normal. No se observa adenopatías mediastínicas. Esqueleto torácico sin lesiones destructivas. Nódulo suprarrenal izquierdo de 19 mm, descrito en exámenes previos.
Impresión diagnóstica: Sin hallazgos significativos.